Descripción de hallazgos:
Árbol tráqueo-bronquial principal permeable. Grandes vasos mediastínicos de trayecto y calibre normal. Pulmones bien insuflados, sin sombras de condensación. Nódulo de 2 mm de diámetro en la periferia del lobulo superior izquierdo. No se observa derrame pleural. No se observa linfonodos mediastínicos aumentados de tamaño. No se observa masa en mediastino anterior. Corazón de tamaño normal.

Impresión:
Sin evidencias de timoma. Pequeño nódulo pulmonar de naturaleza.